Hallazgos:
Se logra adecuado contraste a nivel de arteria pulmonar y ramas segmentarias. No se observan defectos de llene sugerentes de trombos. Arteria pulmonar a nivel de la bifurcación de calibre normal. Cámaras cardiacas de tamaño normal, sin desviación de septo y con relación VD/VI menor a 1. Grandes vasos mediastínicos de trayecto y calibre normal. Árbol tráqueo-bronquial principal permeable. Pulmones hipo insuflados, condensaciones en ambos lóbulos inferiores de aspecto atelectásico. Derrame pleural bilateral de moderada cuantia a izquierda y leve a derecha. No se observa linfonodos mediastínicos aumentados de tamaño. En cortes de abdomen se observa leve neumoperitoneo. Leve aerobilia.

Impresión:
Examen negativo para tromboembolismo pulmonar. Derrame pleural bilateral de moderada cuantía a izquierda y leve a derecha asociado a condensaciones atelectásicas bibasales. Leve neumoperitoneo. Leve aerobilia.